TC de tórax
Hallazgos: Examen artefactuado por movimiento respiratorio. Tubo endotraqueal, en posición baja, a 16 mm de la carina. Atelectasias en ambos lóbulos inferiores, mayor a derecha. La condensación del lóbulo inferior se confunde con la atelectasia en este control. Enfisema pulmonar mal definido por artefactos de movimiento. Derrame pleural bilateral, ha ha aumentado el derrame pleural derecho, de moderada cuantía, y a izquierda presenta leve disminución. Catéter multipropósito con extremo proximal en tercio medio de cavidad pleural izquierda. Corazón aumentado de tamaño, con relación VD/VI > 1 y tronco de arteria pulmonar de 37 mm. No se observa derrame pericárdico. No se observan linfonodos mediastínicos mayores de 10 mm. Vía venosa yugular derecha en vena cava superior. Vía venosa yugular izquierda en tronco venoso braquiocefálico izquierdo. Via venosa subclavia izquierda con extremo distal en vena cava superior. Esqueleto torácico sin lesiones truamáticas ni destructivas. Hematomas pectorales de menor tamaño, residual a izquierda y de menor espesor a derecha respecto a examen previo a derecha. Sonda enteral hasta cuerpo gástrico. Edema de pared torácica.
Impresión: Derrame pleural bilateral, mayor a derecha, que determina atelectasias en los lóbulos inferiores. Signos de hipertensión pulmonar. Enfisema pulmonar. Hematomas pectorales en regresión. Tubo endotraqueal en posición baja.